TC de tórax
Descripción de hallazgos: Tráquea y bronquios principales de calibre normal, permeables. Escasas secreciones traqueales. Han aparecido focos parcheados de condensación y de relleno alveolar bilateral de distribución predominante peribroncovascular, con mayor compromiso en lóbulos superiores, língula y lóbulo medio. Atelectasias bibasales en lóbulos inferiores. Leve derrame pleural bilateral, de hasta 10mm de espesor. Leve cantidad de líquido pericárdico. Corazón de tamaño conservado. Signos tomográficos de anemia. Arteria pulmonar aumentada de diámetro, la que mide hasta 35 mm. Aorta de calibre y trayecto normales. Se ha instalado catéter subclavio derecho con extremo distal en aurícula derecha. Aumento de atenuación en mediastino (hasta 47 UH) de localización principal paratraqueal derecha, con algunas áreas de menor realce, sin definir una colección propiamente tal. Hacia cefálico se origina adyacente a las estructuras vasculares venosas y se extiende hacia caudal en situación para traqueal derecha a la región subcarinal. No presenta efecto masa significativo. No presente en estudio previo. No se observan signos de neumomediastino. No se identifican adenopatías mediastínicas. Catéter venoso subclavio derecho, con extremo distal en aurícula derecha. Vena pericardio frénica izquierda dilatada. Esqueleto torácico sin lesiones de aspecto destructivo ni infiltrativo evidentes. Varices esofágicas.
Impresión: Múltiples focos de condensación bilaterales de distribución predominante peribroncovascular, que pueden estar en contexto de una hemorragia pulmonar o ser secundario a edema pulmonar. Aumento de atenuación del mediastino. Considerar controlar evolución ¿origen inflamatorio infeccioso?, ¿hematoma?. Aumento del diámetro de la arteria pulmonar, que puede reflejar signos de hipertensión pulmonar. Leve derrame pleural bilateral y pericárdico.